TC DE TÓRAX
HALLAZGOS: Árbol tráqueo-bronquial principal permeable. Grandes vasos mediastínicos de trayecto y calibre normal. Aorta ascendente mide 34 mm. Aorta descendente mide 25 mm. Tronco de la arteria pulmonar mide 30 mm. Ateromatosis aórtica y coronaria. Pulmones bien insuflados, sin imágenes de condensación ni nódulos. Enfisema paraseptal y centrolobulillar. No se observan linfonodos mediastínicos mayores de 10 mm en el eje corto, salvo uno prevascular de 11 mm. Corazón de tamaño normal. Hígado disminuído de tamaño, bordes irregulares y múltiples lesiones focales hipodensas asociadas a ascitis. Derrame pleural derecho de moderada cuantía.
IMPRESIÓN: Enfisema pulmonar. Derrame pleural derecho de moderada cuantía. Signos de daño hepático crónico. Lesiones focales hepáticas. Ascitis. Ateromatosis aórtica y coronaria.